TC de tórax

Hallazgos:
Árbol traqueobronquial principal permeable. Cisura accesoria para lóbulo superior derecho. Múltiples opacidades pulmonares parcheadas en vidrio esmerilado, peribroncovasculares y periféricas, que comprometen todos los lóbulos pulmonares. Superficies pleurales sin alteraciones. Corazón de tamaño normal. Pericardio fino. Calcificaciones coronarias y del plano valvular aórtico. Grandes vasos mediastínicos de calibre y trayecto normal. El tronco arteria pulmonar mide 27 mm. Ateromatosis cálcica aórtica y de troncos supraaórticos. Linfonodo paratraqueal derecho bajo de 10 mm. No se identifican otras adenopatías hiliares o mediastínicas mayores 10 mm. Gran hernia hiatal con ascenso gástrico completo y vólvulo gástrico órgano-axial, sin signos de obstrucción. Sin lesiones óseas de aspecto agresivo.

Impresión:
Opacidades pulmonares difusa en vidrio esmerilado, de probable etiología inflamatorio - Infecciosa compatible con neumonía viral por COVID-19. Gran hernia hiatal con ascenso gástrico completo y vólvulo gástrico órgano-axial, sin signos de obstrucción. Ateromatosis aortocoronaria y supra aórtica. Calcificaciones del plano valvular aórtico.